Informe de TC de tórax
Hallazgos: Árbol traqueo-bronquial principal permeable. Parénquima pulmonar sin imágenes de condensación. Pequeño nódulo sólido de 3 mm en el segmento posterior del LSI (imagen 53). Pequeños nódulos calcificados, el mayor de 3 mm, en relación a banda parenquimatosa basal izquierda, de aspecto cicatricial. Corazón de tamaño normal. No se observa derrame pericárdico. Grandes vasos mediastínicos de trayecto y calibre normales. Ateromatosis calcificada aortica y de troncos supraaórticos. No se observan linfonodos mediastínicos aumentados de tamaño. No se observa derrame pleural. Esqueleto torácico sin lesiones destructivas. Cambios degenerativos multisegmentarios de la columna dorsal. Irregularidad de las uniones costocondrales izquierdas. Nódulo hipodenso de 10 mm en el LI de la glándula tiroides.
Impresión: Nódulo pulmonar izquierdo de naturaleza indeterminada. Ateromatosis calcificada aortica. Nódulo tiroideo izquierdo.